Informe de TC de tórax
Descripción de hallazgos: Árbol traqueo-bronquial principal permeable. No se identifican imágenes de condensación. Nódulos pulmonares sólidos de 3 mm en el segmento basal anteromedial del LII (imagen 182), dos de 2 mm en el segmento basal posterior del LII y en el segmento basal anterior del LID (imagen 205) y uno cisural de 2 mm. Superficies pleurales y pericardio sin alteraciones. Corazón de tamaño normal. Grandes vasos mediastínicos de trayecto y calibre normales. Escasa ateromatosis calcificada en el arco aórtico. No se observan linfonodos mediastínicos aumentados de tamaño. Ganglio de 9 mm sobre el manubrio esternal. Esqueleto torácico sin lesiones traumáticas ni infiltrativas evidentes.
Impresión diagnóstica: Pequeños nódulos pulmonares sólidos, de origen indeterminado.